Antecedentes clínicos: Ca de colon etapa IV. Se cuenta con examen previo del 5/8/2014 para comparar.
Hallazgos: Arbol tráqueo bronquial principal permeable. E nódulo pulmonar en el LID es de menor tamaño (actualmente mide 24 mm., antes 32 mm, se acompaña de una pequeña banda atelectásica hacia la región basal posterior ipsilateral. Nódulos pulmonares en LSI de hasta 5 mm, sin cambios respecto a examen previo. Persisten áreas de enfisema pulmonar centrolobulillar y paraseptal y tenue vidrio esmerilado, sin modificaciones. No se observan linfonodos mediastínicos aumentados de tamaño. Corazón de tamaño normal. Pericardio sin alteraciones. Grandes vasos mediastínicos de trayecto y calibre normal, permeables. Ateromatosis de arteria aórtica y sus ramas supraaórticas y coronarias. No se observa derrame pleural. Fracturas costales izquierdas con signos de consolidación.
Impresión: Nódulo pulmonar derecho de menor tamaño respecto a examen previo. Nódulos pulmonares en LSI, estables respecto a examen previo. Enfisema pulmonar leve. Ateromatosis aortocoronaria.